HALLAZGOS: Árbol traqueo bronquial principal permeable. No se observa foco de condensación ni nódulos pulmonares mayor a 3 mm. Superficies pleurales y pericárdicas sin alteraciones. No se observa derrame pleural. Silueta cardiaca de tamaño normal. Grandes vasos mediastínicos son de calibre y trayecto conservado. Linfonodos mediastínicos de tamaño normal. Esqueleto óseo presenta algunas imágenes degenerativas en cuerpos vertebrales.
IMPRESIÓN DIAGNÓSTICA: Examen sin hallazgos significativos.